Tomografía computada de tórax
Hallazgos: Árbol tráqueo-bronquial principal permeable. Con tubo endotraqueal con extremo distal a 2 cm de la carina. Grandes vasos mediastínicos de trayecto y calibre normal. Tronco de la arteria pulmonar mide 28 mm. Pulmones moderadamente insuflados, con condensación y atelectasias de los lóbulos inferiores y moderado derrame pleural bilateral. No se observa linfonodos mediastínicos aumentados de tamaño. Corazón aumentado de tamaño. Con válvulas protésicas aórtica y mitral. En el espesor de la grasa epicárdica adyacente al vértice del ventrículo derecho se visualiza dos acumulos de medio de contraste redondeados, comunicados entre si, de aproximadamente 8 x 11,5 mm, Moderado derrame pericárdico, con dos sondas de drenaje con salida subesternal. Suturas esternales indemnes. Sonda enteral avanzada hasta el abdomen.
Impresión: Derrame pericárdico moderado. No se observa signos sugerentes de mediastinitis. Extravasación de medio de contraste al compartimiento adiposo epicárdico, adyacente a la pared del tracto de salida del VD. Atelectasias pasivas bibasales asociados a moderado derrame pleural bilateral. Reemplazo valvular aortico-mitral.